Descripción de hallazgos: Árbol tráqueo-bronquial principal permeable. Bronquiectasias en ambos campos pulmonares, principalmente a nivel del lóbulo medio y lóbulo superior izquierdo. Defectos de llene excéntricos de a nivel de la rama del lóbulo superior derecho que se extiende al segmento posterior del LSD, y a nivel de la rama del lóbulo inferior izquierdo que se extiende a los segmentos basales del LII. Aumento del calibre de la arteria pulmonar hasta 36mm. Dilatación de cámaras cardiacas con prominencia de cavidades derechas y engrosamiento miocárdico ventricular derecho. Patrón de atenuación en mosaico en ambos campos pulmonares, con bandas atelectásicas bilaterales. No se observa derrame pleural. No se observa linfonodos mediastínicos aumentados de tamaño. Hernia hiatal por deslizamiento.
Impresión: Signos de TEP crónico bilateral, con trombos a nivel de las ramas del lóbulo superior derecho e inerior izquierdo. Signos de hipertensión pulmonar. Cardiomegalia con crecimiento de cavidades derechas. Bronquiectasias bilaterales. Hernia hiatal por deslizamiento.